Informe de TC de tórax
Descripción de hallazgos: Vía aérea permeable. Corazón de configuración normal. No se observa derrame pericárdico. No se reconocen linfonodos mediastínicos mayores de 10 mm de diámetro de eje menor. Focos de condensación peribronquiolar en la base pulmonar izquierda. Atelectasias subsegmentarias en la língula y base pulmonar derecha. Leve derrame pleural izquierdo. Compromiso degenerativo la columna dorsal. Catéter venoso yugular derecho con extremo distal en la unión, atrial inferior. Hernia hiatal con ascenso de líquido ascítico y parte del fondo gástrico. Varices periesofágicas.
Impresión diagnóstica: Relleno alveolar peribronquiolar pulmonar basal izquierdo de probable etiología inflamatoria infecciosa. Leve derrame pleural izquierdo. Hernia hiatal con ascenso de líquido ascítico y parte del fondo gástrico. Varices periesofágicas.